INFORME DE TC DE TÓRAX
HALLAZGOS: Traquea y bronquios principales permeables. Pulmones adecuadamente insuflados, no se observan focos de condensación ni nódulos. Fina densidad lineal de aspecto residual en el segmento anterior del LSD. Grandes vasos mediastínicos de trayecto y calibre normales, permeables. No se observan adenopatías mediastínicas ni hiliares. Corazón de tamaño normal, no hay derrame pericárdico. No se observa derrame pleural ni neumotórax. Estructura ósea sin hallazgos de relevancia que consignar.
IMPRESIÓN: Examen sin hallazgos de relevancia que consignar.